Informe de TC de tórax
Descripción de hallazgos: Traquea y bronquios principales permeables, de calibre conservado. Se observa regresión de los focos de condensación descritos en examen previo, con persistencia de áreas de vidrio esmerilado y engrosamiento septal interlobulillar, principalmente en ambos lóbulos superiores. Leve derrame pleural derecho, de menor cuantía respecto a examen previo. Derrame pleural laminar a izquierda. Tronco de la arteria pulmonar levemente aumentada de calibre, mide 32 mm, sin cambios significativos respecto a examen previo. Aorta ascendente mide 38 mm y la descendente 25 mm, dentro de rango normal. Corazón levemente aumentado de tamaño, sin variaciones significativas respecto a examen anterior. Pericardio sin alteraciones. Ateromatosis aórtica y de arterias coronarias. Linfonodos mediastínicos levemente aumentados de tamaño, sin mayores cambios. Estructura ósea conservada.
Impresión diagnóstica: Regresión de focos de condensación visualizados en examen previo, con persistencia de áreas de vidrio esmerilado, principalmente en lóbulos superiores, asociado a engrosamiento de septos interlobulillares y derrame pleural de menor cuantía en comparación con tomografía anterior. Hallazgos compatibles con edema pulmonar en remisión.